Informe de TC de tórax

Descripción de hallazgos:
Árbol traqueo-bronquial principal permeable. No se observan imágenes de condensación pulmonar. Nódulo sólido de 7 mm (132) en el segmento posterior de lóbulo superior derecho, sin cambios respecto a estudio previo. El resto de los nódulos menores a 4 mm, algunos calcificados sin cambios de tamaño respecto a estudio previo. Superficies pleurales y pericardio sin alteraciones. Corazón de tamaño normal. Calcificaciones de arterias coronarias. Grandes vasos mediastínicos de calibre y trayecto conservado. No se observan adenopatías mediastínicas. Cambios degenerativos de columna dorsolumbar. No se observan lesiones infiltrativas evidentes en el esqueleto torácico.

Impresión:
Nódulos pulmonares sin cambios de tamaño respecto a estudio previo.